Informe de TC de tórax

Hallazgos:
Tubo traqueal con su extremo a nivel de la carina, insinuado en bronquio derecho. Bronquios principales permeables. Parénquima pulmonar poco insuflados, atelectasia pasiva compresiva de segmentos basales de ambos lóbulos inferiores. Pequeños focos aislados lobulillares de consolidación parcial de distribución difusa. Derrame pleural bilateral, de leve cuantía, sin realce de las hojas pleurales. Vía venosa yugular bilateral, la derecha con material hipodenso en torno a catéter, con extremos distales en vena cava superior y aurícula derecha. Corazón de tamaño aumentado. Aorta torácica de calibre normal. Arteria pulmonar de un diámetro de 30 mm. Sonda enteral por esófago torácico con extremo distal a nivel abdominal. Elevación de ambos hemidiafragmas en el contexto de ascitis.

Impresión:
Atelectasia pasiva de ambos lóbulos inferiores, pequeños focos de consolidación parcial lobulillares. Derrame pleural bilateral de escasa cuantía. Signos de hipertensión pulmonar, cardiomegalia. Material organizado pericatéter, probablemente un trombo, yugular derecho,